TOMOGRAFÍA COMPUTADA DE TÓRAX
Antecedente clínico: Tabaquismo. Tráquea y bronquios principales permeables. Estructuras vasculares mediastínicas de trayecto y calibre normales. Escasas calcificaciones en la raíz aórtica. No se observa linfonodos mediastínicos aumentados de tamaño. Enfisema paraseptal leve a moderado, con trazas de enfisema centrolobulillar y algunos focos de densidades reticulares intralobulillares en lóbulos superiores con bronquiolectasias por tracción. Tenues densidades nodulares intra lobulillares de distribución predominante en lóbulos superiores. Nódulo sólido de 3 mm de diámetro en el lóbulo inferior derecho (imagen 185). Corazón de tamaño normal. Pericardio fino.
IMPRESIÓN: Enfisema leve a moderado con focos de fibrosis cortical asociada a tabaco. Pequeño nódulo pulmonar de naturaleza indeterminada. Densidades centrolobulillares compatibles con bronquiolitis respiratoria asociada a tabaco.